TC DE TÓRAX

HALLAZGOS:
Árbol traqueo bronquial principal permeable. Parénquima pulmonar con opacidades reticulares, con gradiente apico-basal, asociado a extensa panalización, bronquiectasias y bronquiolectasias por tracción, que impresionan, en comparación con examen previo, con progresión. Han aparecido áreas de vidrio esmerilado de predominio apical izquierdo y, en menor medida, en lóbulos inferiores. No se observan imágenes de condensación. No se observa derrame pleural ni neumotórax. Foco de engrosamiento pleural alargado en el lóbulo superior derecho, sin cambios. Grandes vasos mediastínicos de calibre normal. Aorta ascendente de 31 mm y el tronco de la arteria pulmonar mide 27 mm. Placas de ateroma calcificadas aórticas. Linfonodos axilares y mediastínicos aumentados de tamaño, el mayor subaórtico, mide 19 mm, sin cambios significativos con respecto a examen previo. Corazón de tamaño normal. Ateromatosis cálcica de arterias coronarias.

IMPRESIÓN:
Enfermedad pulmonar intersticial difusa fibrótica, con patrón compatible con UIP, con progresión respecto a examen previo. Opacidades en vidrio esmerilado bilaterales, que pueden estar en contexto de exacerbación o corresponder a áreas de fibrosis. Adenopatías mediastínicas y axilares, estables en tamaño. Ateromatosis cálcica aórtica y coronaria.